Informe de TC de tórax
Descripción de hallazgos: Tráquea y bronquios permeables, de calibre normal. No se observan focos de condensación o nódulos sospechosos. Linfonodo cisural derecho. Superficies pleurales normales, sin derrame. Aorta torácica y arteria pulmonar de calibre conservado. Vía venosa en vena cava superior. Corazón de tamaño normal. Linfonodos hiliares y mediastínicos de tamaño normal. No se identifican lesiones óseas.
Impresión: Examen sin evidencias de diseminación en el tórax.